INFORME DE TC DE TÓRAX
HALLAZGOS: Árbol tráqueo-bronquial principal permeable, con contenido endoluminal hipodenso que puede corresponder a secreciones. Grandes vasos mediastínicos de trayecto y calibre normales. Pulmones poco insuflados. Focos de condensación bibasales. Leve derrame pleural bilateral. No se observa linfonodos mediastínicos aumentados de tamaño. Linfonodo hiliar izquierdo aumentado de tamaño. Corazón aumentado de tamaño, con crecimiento de aurícula y ventrículo derechos. Nódulos tiroideos hipodensos bilaterales de hasta 6 mm. Catéter venoso yugular derecho con extremo en aurícula derecha. Esófago ocupado por dos sondas enterales, con extremos infradiafragmáticos.
IMPRESIÓN: Focos de condensación bibasales de aspecto atelectásico asociados a leve derrame pleural bilateral. Linfonodo hiliar izquierdo aumentado de tamaño, inespecífico. Cardiomegalia con crecimiento de cavidades derechas. Nódulos tiroideos bilaterales.